Tomografía computada de tórax

Hallazgos:
Árbol tráqueo-bronquial principal permeable. Calcificaciones parietales aorticas y vasos supraaórticos. Tortuosidad del tronco arterial braquiocefálico derecho. Tronco de la arteria pulmonar de calibre normal. No se observa linfonodos mediastínicos aumentados de tamaño. Densidades reticulares intralobulillares con bronquioloectasias por tracción y panalización de distribución preferentemente cortical y con gradiente cráneo caudal en ambos pulmones. Nódulo de 5 y 7 mm de diámetro en segmentos basales del lobulo inferior izquierdo. No se observa derrame pleural. Corazón de tamaño normal. Calcificaciones en arterias coronarias.

Impresión diagnóstica:
Fibrosis pulmonar con patrón de distribución compatible con UIP. Pequeños nódulos pulmonares de naturaleza indeterminada en el lobulo inferior izquierdo. Ateromatosis calcica aortica y coronaria.